Informe de TC de tórax

Hallazgos:
Árbol tráqueo-bronquial principal permeable. Grandes vasos mediastínicos de trayecto y calibre normal. Pulmones bien insuflados, sin imágenes de condensación ni neumotórax. Nódulo subpleural en el segmento lateral del lóbulo medio. Nódulo de 4 mm en el segmento basal lateral del lóbulo inferior derecho. Banda atelectásica basal derecha. Imagen lineal endobronquial del bronquio lobar inferior izquierdo, que se modifica bajo maniobra tusígena, que parece corresponder a secreciones. No se observan linfonodos mediastínicos aumentados de tamaño. Corazón de tamaño normal. Calcificaciones parietales aorticas y de arterias coronarias Hígado con disminución en su densidad en forma difusa.

Impresión diagnóstica:
Nódulos pulmonares derechos de naturaleza indeterminada. Banda atelectásica basal derecha. Ateromatosis aortica y coronaria. Esteatosis hepática.